Tomografía computada de tórax
Hallazgos: Contraste adecuado de la arteria pulmonar y sus ramas hasta nivel segmentario. No se observa defecto de llene sugerente de trombo. Tronco de la arteria pulmonar de calibre normal Opacidades pulmonares bilaterales en vidrio esmerilado. Derrame pleural bilateral de moderada cuantía. Gran hernia hiatal. Corazón de tamaño normal.Electrodos de marcapasos en aurícula derecha y VD.
Impresión: Sin evidencia de tromboembolia pulmonar. Derrame pleural bilateral. Opacidades pulmonares en vidrio esmerilado, inespecíficas.